TC DE TÓRAX

HALLAZGOS:
Examen técnicamente adecuado, con buena opacificación de la arteria pulmonar y sus ramas. Defectos de llenado centrales y dilatación en las ramas segmentarias y subsegmentarias hacia el lóbulo superior, medio e inferior derecho, sugerentes de trombos. Otros defectos en ramas subsegmentarias basales posterior y anteromedial del lóbulo inferior izquierdo. El tronco de la arteria pulmonar dilatado, mide 34 mm. Cámaras cardíacas de tamaño conservado, con adecuada relación entre sus ventrículos. Ateromatosis calcificada de aorta y vasos supraaórticos. No se observaron adenopatías. Superficies pleurales y pericardio sin lesiones. Árbol traqueobronquial principal permeable. No se identifican focos de condensación. Nódulo sólido de 6 mm en el segmento anterior del LSD (img 128). No se observan lesiones óseas de aspecto agresivo.

IMPRESIÓN:
Tromboembolismo pulmonar segmentario derecho y subsegmentario bilateral de aspecto agudo. Dilatación del tronco de la arteria pulmonar, sugerente de hipertensión pulmonar. Nódulo sólido en el LSD, de naturaleza indeterminada. Ateromatosis aórtica.